HALLAZGOS: Tráquea y bronquios de calibre normal, permeables. Divertículo traqueal posterolateral derecho. No se identifica lesiones nodulares pulmonares ni áreas de condensación. No hay evidencias de derrame pleural. Corazón de tamaño normal. Arteria pulmonar de calibre conservado. Aorta de calibre y trayecto normales. No se reconoce adenopatías en mediastino. Nódulo tiroideo derecho de 7 mm. No se identifica lesiones óseas destructivas.
IMPRESIÓN: Examen sin evidencias de diseminación al tórax. Pequeño nódulo tiroideo derecho.